Hallazgos:
Vía aérea principal permeable. No se observa focos de condensación ni nódulos pulmonares mayores de 4 mm. Atelectasias subsegmentarias en língula, lóbulo medio y lóbulos inferiores. No se observa derrame pleural. Grandes vasos mediastínicos permeables y de calibre conservado. Reservorio de quimioterapia subcutáneo pectoral derecho con catéter con extremo distal insinuado en aurícula derecha. Corazón de tamaño normal. No se observa derrame pericárdico. Han aparecido varios linfonodos mediastínicos paracardíacos aumentados de tamaño hasta 9 mm a derecha y en las cadenas mamarias, siendo el mayor a derecha de 6 mm. Esqueleto torácico sin lesiones destructivas. Pequeños nódulos hipodensos tiroideos izquierdos, sin cambios.

Impresión diagnóstica:
Adenopatías mediastínicas, no presentes en examen previo.